Hallazgos: Árbol traqueo bronquial principal sin alteraciones. En la língula se observa una condensación de morfología triangular, de contornos espiculados, con broncograma aéreo en su interior y retracción de la cisura, sospechoso de una lesión neoplásica. Opacidades lineales irregulares de predominio cortical bilateral, con discreto vidrio esmerilado, sin panalización o dilatación bronquial. Superficies pleurales y pericardio sin alteraciones. No se observa nódulos pulmonares mayores a 2 mm. Corazón de tamaño normal. Grandes vasos mediastínicos de trayecto y calibre normales. El tronco de la arteria pulmonar mide 26 mm, la aorta ascendente 29 mm y la aorta descendente 23 mm. No se observa linfonodos mediastínicos aumentados de tamaño. Esqueleto torácico sin lesiones. Incidentalmente se observa en la vesícula biliar cálculos calcificados en la periferia.
Impresión: Foco de ocupación del espacio aéreo lingular de aspecto sospechoso de una neoplasia pulmonar. Indispensable estudio histológico. Signos de enfermedad pulmonar intersticial sin patrón UIP